Hallazgos: Árbol traqueo bronquial principal permeable. Leve engrosamiento parietal de bronquios segmentarios de ambos lóbulos inferiores, bronquiectasias cilindricas en LII. Atelectasias subsegmentarias en lóbulo inferior izquierdo y língula. No se observan focos de condensación ni nódulos. Superficies pleurales y pericardio sin alteraciones. Dilatación de aorta ascendente, mide hasta 44 mm. Resto de grandes vasos mediastínicos de calibre y trayecto conservado. Arco de ramificación con variante bovina. Corazón de tamaño normal. Calcificaciones severas en plano valvular aórtico. Linfonodos mediastínicos de tamaño normal. Pequeña hernia hiatal por deslizamiento. Aumento difuso de tamaño tiroideo, con pequeña imagen nodular, en lóbulo tiroideo derecho.
Impresión diagnóstica: Sin evidencia de diseminación. Bronquiectasias en LII, cambios inflamatorios de vía aérea. Signos de estenosis con esclerosis calcificada de la válvula aortica, y dilatación de aorta ascendente. Pequeña hernia hiatal. Bocio tiroideo, asociado a nódulo tiroideo derecho, se sugiere estudiar en forma dirigida, con ultrasonido.